Informe de TC de tórax
Hallazgos: En el territorio vascular pulmonar no se observan defectos de llene que sugieran tromboembolismo. El tronco de la arteria pulmonar mide 2.7 cm. y la relación ventrículo derecho-ventrículo izquierdo es menor de 1. Ateromatosis aórtica difusa con algunas de las placas calcificadas. Moderada estenosis en el origen de la arteria subclavia izquierda. Corazón aumentado de tamaño a expensas principalmente de las cavidades izquierdas. No se observan linfonodos mediastínicos aumentados de tamaño. Tráquea y bronquios principales permeables. Derrame pleural bilateral mayor a derecha. Engrosamiento de paredes bronquiales en las regiones centrales de ambos pulmones, probablemente por edema intersticial. Glándulas suprarrenales normales. Condensación en el lóbulo inferior derecho asociado al derrame y bandas atelectásicas basales izquierdas.
Impresión: Examen negativo para tromboembolismo pulmonar. Cardiomegalia. Hallazgos sugerentes de edema pulmonar intersticial. Derrame pleural bilateral mayor a derecha, asociado a condensación en el lóbulo inferior derecho. Ateromatosis aórtica difusa. Estenosis del origen de la arteria subclavia izquierda.